Tomografía computada de tórax

Descripción de hallazgos:
Árbol tráqueo-bronquial principal permeable. Aorta ascendente de 32 mm, aorta descendente de 26 mm y tronco de arteria pulmonar de 24 mm. Placas de calcio en aorta y arterias coronarias. Persisten 2 pequeños nódulos en el lóbulo medio derecho, sin cambios con respecto a examen previo. Superficies pleurales sin alteraciones. Linfondos mediastínicos de tamaño normal. Corazón de tamaño normal. Esqueleto torácico sin lesiones.

Impresión diagnóstica:
Pequeños nódulos pulmonares sin cambios respecto a examen previo. Aterosclerosis aórtica y coronaria